HALLAZGOS: Árbol traqueo-bronquial principal permeable. Enfisema centrolobulillar moderado y paraseptal leve de predominio en lóbulos superiores. No se observa imágenes de condensación pulmonar. Nódulo sólido de 5 mm en el segmento anterior del lóbulo superior derecho, sin cambios respecto a estudio previo. Opacidades reticulares y en vidrio esmerilado periféricas bilaterales, de predominio basal, asociadas a bronquiectasias y bronquiolectasias por tracción y algunas áreas de panal en segmentos inferiores, similar a estudio previo. Superficies pleurales y pericardio sin alteraciones. Corazón aumentado de tamaño a expensas de cavidades izquierdas. Cambios postquirúrgicos de by-pass coronario. Leve adelgazamiento septo apical del VI, posiblemente secuela de infarto. Extensas calcificaciones en aorta. Leve dilatación de la aorta a nivel diafragmático, mide 30 mm. Adenopatía paratraqueal baja derecha de 13 mm e hiliares de 12 mm. Esófago dilatado con contenido hidroaéreo y ascenso del fundus gástrico al tórax. Suturas de esternotomía. Cambios degenerativos en columna tóraco-lumbar. No se identifica lesiones óseas infiltrativas.
IMPRESIÓN: Enfermedad pulmonar intersticial fibrosante con patrón de UIP y enfisema pulmonar, similar a estudio previo. Ateromatosis aortocoronaria. Adenopatías mediastínicas e hiliares. Hernia hiatal.